TC de tórax
Hallazgos: Se logra adecuado contraste a nivel de arteria pulmonar y ramas segmentarias. No se observan defectos de llene sugerentes de trombos. Arteria pulmonar a nivel de la bifurcación de calibre normal, tronco de 28 mm. Cámaras cardiacas de tamaño normal, sin desviación de septo y con relación VD/VI menor a 1. Árbol tráqueo-bronquial principal permeable. Grandes vasos mediastínicos de trayecto y calibre normal. Se observa un extenso enfisema centrolobulillar en ambos campos pulmonares. Imagen de condensación basal derecha, en el segmento posterior y lateral, con areas de engrosamiento peribroncovascular y septal periférico. Se observa una adenopatia hiliar derecha, de 15 mm de diámetro la mayor
Impresión: Examen negativo para tromboembolismo pulmonar. Condensacion basal derecha. Por la asociación con adenopatías y compromiso del intersticio axial y periferico, los diagnósticos diferenciales a considerar son neumonía vs neoplasia. Enfisema centrolobulillar extenso.